Hallazgos: El nódulo mixto conocido de bordes espiculados en el lóbulo medio (imagen 128), no presenta cambios significativos. Mide aproximadamente 28 mm de diámetro, con componente sólido de 22 mm. Retrae la cisura menor. Nódulo solido paracisura con aspecto de linfonodo, sin cambios. No se identifican linfonodos mediastínicos ni hiliares mayores a 10 mm. Esqueleto torácico sin lesiones traumáticas ni destructivas. Árbol traqueo-bronquial principal permeable. Nódulos hepáticos hipodensos, de aspecto quístico, sin cambios.
Impresión: Nódulo pulmonar mixto persistente del LM, con alta sospecha de lesión neoplásica .